Descripción de hallazgos:
Tráquea y bronquios permeables, de calibre normal. Pulmones hipoinsuflados. Opacidades de relleno alveolar peribronquial en el pulmón derecho. No se observa derrame pleural. Grandes vasos de trayecto y calibre conservado. Ateroesclerosis aórtica y de arterias coronarias. Corazón aumentado de tamaño. Pericardio sin alteraciones. Linfonodos hiliares y mediastínicos normales. Sonda enteral avanzada al abdomen.

Impresión diagnóstica:
Opacidad de relleno alveolar peribronquial que puede corresponder a un compromiso inflamatorio o infeccioso pulmonar. Se sugiere controlar.